Informe de TC de tórax

Hallazgos:
Se observa importante artefacto de movimiento y falta de inspiración lo que dificulta la interpretación de las imágenes. En este contexto el árbol traqueo bronquial impresiona permeable, con secreciones a nivel de la tráquea. No se evidencian focos de condensación. Tenue aumento de la atenuación en vidrio esmerilado y engrosamiento intersticial intralobulillar en lóbulo superior derecho. Finas bandas de aspecto atelectásico bibasales. Grandes vasos mediastínicos de trayecto conservado. Se evidencian múltiples placas de ateroma calcificado a nivel de aorta y arterias coronarias. Calcificaciones parciales de anillo valvular mitral y aórtico. Arteria pulmonar de calibre aumentado a nivel del tronco de hasta 30 mm. No se observan linfonodos aumentados de tamaño a nivel mediastínico ni hiliar. Corazón de tamaño conservado. No se evidencian signos de derrame pleural ni neumotórax.

Impresión:
Compromiso pulmonar intersticial en lóbulo superior derecho, de aspecto inespecífico. Ateromatosis cálcica aórtica y coronaria. Signos de hipertensión pulmonar.